Hallazgos: Árbol tráqueo-bronquial principal permeable. Grandes vasos mediastínicos de trayecto y calibre normal. Aorta ascendente de 28 mm de diámetro. Aorta descendente de 20 mm de diámetro. Tronco arteria pulmonar de 24 mm de diámetro. Pulmones bien insuflados. Extensos focos de condensación en LSD, lóbulo medio y segmentos basales del LII, sin evidencia de cavitación. No se observan nódulos. Linfonodos mediastínicos paratraqueales y subcarinales de hasta 10 mm. Corazón de tamaño normal. Atelectasias pasiva en lóbulo inferior izquierdo. Derrame pleural bilateral leve no loculado, con un espesor aproximado de 15 mm a derecha y 11 mm a izquierda. Área en vidrio esmerilado subpleural en segmento apicoposterior del LSI.
Impresión: Neumonía multifocal. Derrame pleural bilateral escaso. Atelectasia parcial del LII.